Descripción de hallazgos:
Árbol tráqueo-bronquial principal permeable. Grandes vasos mediastínicos de trayecto y calibre normal. Pulmones poco insuflados. Nódulo calcificado de 2 mm en el segmento lingular del lóbulo superior izquierdo. Moderado derrame pleural bilateral mayor a izquierda, con atelectasia pasiva del parénquima pulmonar adyacente. No se observa linfonodos mediastínicos aumentados de tamaño. Placas de calcio en la pared aórtica. Corazón de tamaño normal. Esófago distendido, con dudoso engrosamiento parietal a nivel de la unión gastro-esofágica.

Impresión:
Moderado derrame pleural bilateral mayor a izquierdo. Dudoso engrosamiento a nivel de la unión gastro-esofágica que se sugiere estudiar de forma dirigida. Aterosclerosis aórtica.